Informe de TC de tórax

Descripción de hallazgos:
Adecuada opacificación del tronco en arteria pulmonar, se observa dilatado, de 36 mm de diámetro. No se observan defectos de llenado hasta ramas segmentarias. Corazón marcadamente aumentado de tamaño, con crecimiento de cámaras derechas y relación VD / VI mayor a 1. Grandes vasos mediastínicos de trayecto y calibre normal, permeables. Corchetes metálicos en región cervical. Tubo de drenaje en lecho tiroideo. Leve cantidad de enfisema de la pared torácica anterior, probablemente post quirúrgico. No se observa derrame pleural o neumotórax. Atelectasias subsegmentarias del lóbulo inferior derecho, en su aspectos posteriores. Algunos focos parcheados de opacidad en vidrio esmerilado en ambos lóbulos inferiores. No se observa derrame pericárdico ni adenopatías mediastínicas.

Impresión:
Examen sin evidencias de tromboembolismo pulmonar. Cardiomegalia, con mayor crecimiento de cámaras derechas. Hipertensión arterial pulmonar.